Hallazgos:
Tráquea y bronquios principales permeables, de calibre conservado. Parénquima pulmonar sin imágenes de condensación ni nódulos mayores de 4 mm. Persisten bandas atelectásicas bibasales y en língula, sin cambios respecto a examen previo. No se observa derrame pleural ni neumotórax. Grandes vasos mediastínicos de trayecto y calibre conservados. Linfonodos paratraqueales superiores e inferiores derechos, prevasculares, paracardiacos derechos y retrocrurales menores de 10 mm, sin cambios respecto a exámenes previos. Corazón de tamaño normal. No se observa derrame pericárdico. Esqueleto torácico sin alteraciones. Implantes mamarios bilaterales.

Impresión diagnóstica:
Examen sin cambios significativos respecto a estudios previos.